TC de tórax
Hallazgos: Adecuada opacificación de la arteria pulmonar y sus ramas. Se observa un defecto de llene en la arteria segmentaria para el segmento anterior del lóbulo superior izquierdo. La arteria pulmonar mide 3,2 cm de diámetro. La relación VD/VI mayor a uno. Árbol traqueobronquial principal permeable. Enfisema bilateral paraseptal y centroacinar de predominio en lóbulos superiores,. Derrame pleural bilateral. Condensaciones basales bilaterales mayor a derecha. No observo adenopatías mediastínicas.
Impresión: TEP segmentario, asociado a signos de HTP y sobrecarga derecha. Enfisema pulmonar